Informe de TC de tórax

Hallazgos:
Prótesis de aorta ascendente supracoronaria que se extiende por aproximadamente 50 mm, y diámetro de hasta 32 mm sin colecciones adyacentes. Dilatación aneurismática fusiforme del arco aórtico, que mide hasta 45 mm (previo 44 mm) y de la aorta descendente con diámetro de hasta 39 mm (previo 38 mm), con trombo endoluminal de 15 mm de espesor, sin variaciones significativas respecto a estudio anterior. Ateromatosis calcificada sin cambios. No se observan salientes de perfil de la pared aórtica sugerente de úlceras ni signos de hematoma intramural. Medidas de la aorta: Segmento Medida (mm) Anillo valvular aórtico 24 Porción sinusal 32 Unión sino-tubular 26 Aorta ascendente proximal 27 Aorta ascendente distal 26 Arco aórtico transverso 36 Arco aórtico distal 38 Istmo 39 Aorta descendente 39 Aorta infradiafragmática 31 Aorta a la altura del tronco celíaco 27 Aorta a la altura de la arteria mesentérica superior 24 Tronco de la arteria pulmonar de 22 mm de diámetro. Corazón de tamaño normal. Linfonodos mediastínicos de tamaño normal. Superficies pleurales sin alteraciones. Derrame pericárdico laminar. Árbol traqueo-bronquial principal permeable. Pequeño nódulo triangular de 4 mm, adyacente a cisura izquierda con aspecto de linfonodo intrapulmonar. Pulmones adecuadamente insuflados, sin imágenes de condensación ni otros nódulos mayores de 4 mm. Pequeñas bandas atelectásicas periaórticas izquierdas. Signos de esternotomía con alambres de esternorrafia continuos. Clips vasculares metálicos infraclaviculares derechos.

Impresión:
Prótesis de la aorta ascendente supracoronaria, sin signos de complicación. Aneurisma de arco aórtico y aorta descendente, con trombo endoluminal, sin variaciones de tamaño significativas. Derrame pericárdico laminar.